HALLAZGOS: Árbol traqueo-bronquial principal permeable. Extensas opacidades en vidrio esmerilado de predominio periférico que comprometen todos los lóbulos pulmonares, de mayor densidad en ambos lóbulos superiores, asociados a zonas de engrosamiento intersticial determinando patrón en empedrado principalmente en tercios medios de ambos campos pulmonares. Algunas de las opacidades tienen morfología redondeada. Cambios fibrosos apicales bilaterales. Áreas de retículo periférico y algunas bronquiolectasias en el LID. Superficies pleurales y pericardio sin alteraciones. Corazón de tamaño normal. Grandes vasos mediastínicos de trayecto y calibre normales. Linfonodos mediastínicos levemente aumentados de tamaño. Cambios degenerativos de la columna dorsal.
IMPRESIÓN: Hallazgos pulmonares típicos para neumonía COVID-19. Signos de fibrosis apical y enfermedad intersticial que se sugiere evaluar diferidamente.